TC de tórax
Hallazgos: Árbol traqueo-bronquial principal permeable. Pulmones adecuadamente insuflados, sin imágenes de condensación ni nódulos mayores de 4mm. Superficies pleurales y pericardio sin alteraciones. Corazón de tamaño normal. Grandes vasos mediastínicos de trayecto y calibre normales. No se observan linfonodos mediastínicos aumentados de tamaño. Esqueleto torácico y arcos costales sin lesiones. Incidentalmente se identifican hasta 5 lesiones hipodensas focales hepáticas, la mayor de 8 mm de diámetro, posiblemente quísticas.
Impresión: Examen sin hallazgos de significado patológico.